TC de tórax
Hallazgos: Tráquea y bronquios principales permeables. No se observa focos de consolidación. No hay evidencias de derrame pleural. Superficies pleurales lisas. Grandes vasos mediastínicos de trayecto y calibre normales. Corazón de tamaño normal. No se observa linfonodos mediastínicos aumentados de tamaño.
Impresión: Tomografía computada de tórax sin evidencias de diseminación intratorácica.